Informe de TC de tórax
Hallazgos: Vía aérea central permeable. No se observa imágenes de condensación ni nódulos de carácter sospechoso. En particular, no se observa lesiones en relación a la opacidad descrita en radiografía previa, más bien impresiona que correspondía a suma de densidades. Superficies pleurales y pericardio sin alteraciones. Corazón de tamaño normal. Grandes vasos mediastínicos de trayecto calibre normales. Tronco de la arteria pulmonar de 25 mm de diámetro. Tejido tímico en el mediastino anterior, posiblemente hiperplasia. No se observa linfonodos mediastínicos aumentados de tamaño. Linfonodo calcificado axilar izquierdo. Esqueleto torácico sin lesiones destructivas evidentes.
Impresión diagnóstica: Examen sin evidencias de diseminación secundaria en el tórax de primario conocido.